Informe de TC de tórax

Hallazgos:
Adecuado contraste del tronco de la arteria pulmonar hasta las ramas subsegmentarias. Se observa un defecto de llene cabalgado en la rama para el segmento lingular y anterior del lóbulo superior izquierdo, parcialmente obstructivo. También se aprecia un trombo que cabalga en la bifurcación de los segmentos lateral y posterior del lóbulo inferior derecho El resto de las ramas se observan de calibre conservado y permeables. Aorta y vasos supraaórticos de calibre conservado y permeables. Cavidades cardíacas sin alteraciones. No se observan linfonodos mediastínicos aumentados de tamaño. Parénquima pulmonar de adecuada densidad, sin focos de condensación ni nódulos. No se observa derrame pleural ni neumotórax. Lesiónes de aspecto no agresivo, espongiforme en el cuerpo de D3-D4-D9, con compromiso de los elementos posteriores de D3, compatible con hemangiomas.

Impresión:
Tromboembolismo pulmonar. Hemangiomas de cuerpos vertebrales.